Hallazgos:
Derrame pleural masivo a derecha, con nivel hematocrito, determina atelectasia subtotal del pulmón derecho, de valoración limitada pues no se usó contraste ev. Árbol tráqueo-bronquial principal permeable. Grandes vasos mediastínicos de trayecto y calibre normal. Bandas atelectásicas en lobulo inferior izquierdo. Nódulo pulmonar sólido de 6 mm en segmento lingular. Linfonodo hiliar izquierdo de 8 mm de diámetro. Corazón de tamaño normal. Válvulas protésicas mitral y aortica. Derrame pericardico moderado a severo, liquido laminar retroesternal y mediastinico, mínimo neumomediastino. Vía venosa con extremo distal en vena cava superior. Suturas de esternotomía sin evidencia de fractura.